TC de tórax

Hallazgos:
Prótesis en aorta ascendente. No se identifica flap de disección en la aorta ascendente. El flap de disección descrito en estudio previo persiste desde el arco aórtico hacia distal y su compromiso se mantiene, extendiéndose además ahora a la arteria subclavia derecha. El lumen verdadero aórtico está disminuido de calibre hasta un 70% aproximadamente, identificándose al menos 5 puntos de reentrada en la aorta descendente. Líquido laminar y aumento de densidad del tejido adiposo de en el mediastino medio, asociado a leve cantidad de líquido pericárdico, con algunas imágenes hipodensas que pueden corresponder a material de hemostasia y/o gas, sin constituirse colecciones mediastínicas delimitadas. Tronco arteria pulmonar de calibre normal. Catéter Swan-Ganz con extremo distal en rama segmentaria lateral del lóbulo medio. Corazón sin cambios, con secuelas isquémicas y aneurisma sacular apical en VI. Linfonodos mediastínicos de tamaño normal. Ha aparecido derrame pleural bilateral, leve a derecha y moderado a izquierda. Árbol tráqueo bronquial principal permeable. Atelectasia parcial de lóbulos inferiores. Enfisema centrolobulillar pulmonar moderado. Catéter venoso central yugular derecho con extremo distal en vena cava superior. Catéter venoso central yugular izquierdo con extremo distal en vena innominada. Catéter epicutáneo derecho, con extremo distal en vena subclavia derecha. Tubo endotraqueal con extremo distal a 39 mm de la carina. Tubos de drenaje pleurales y mediastínico subxifoideos aparentemente bien situados. Alambres de esternotomía bien alineados, continuos, sin focos de osteolisis esternal. Signos de edema del tejido adiposo subcutáneo de la pared torácica.

Impresión:
Cambios post-quirúrgicos mediastínicos. Derrame pleural bilateral, leve a derecha y moderado a izquierda. Disección aórtica desde el arco aórtico hacia distal, con extensión a troncos supraaórticos. Resto sin cambios significativos.